Informe de TC de tórax

Hallazgos:
Árbol traqueo bronquial principal permeable. No se observan focos de condensación ni nódulos pulmonares sospechosos. Superficies pleurales y pericardio sin alteraciones. Corazón de tamaño normal. Grandes vasos mediastínicos de trayecto y calibre normales. No se observan linfonodos mediastínicos aumentados de tamaño. No se observan lesiones del esqueleto torácico. Glándula tiroides estructura heterogénea.

Impresión:
Examen sin hallazgos significativos.